Informe de TC de tórax

Hallazgos:
Árbol traqueo bronquial principal permeable, traqueocele posterolateral derecho de 4 mm en tráquea media. Cambios postquirúrgicos periféricos basales en el lóbulo inferior derecho, en relación a resección del nódulo descrito previamente. Se mantiene nódulo calcificado en mismo lóbulo, benigno, sin variaciones. No se observan otros nódulos pulmonares sospechosos. No se observan focos de condensación. Espacios pleurales y pericardio sin lesiones. Corazón de tamaño normal. Grandes vasos mediastínicos de calibre y tamaño normal No se observan linfonodos mediastínicos aumentados de tamaño Esqueleto torácico sin lesiones.

Impresión:
Cambios postquirúrgicos en lóbulo inferior derecho. Resto del examen sin hallazgos patológicos.